TC de tórax
Antecedentes clínicos de carcinomatosis peritoneal en estudio. Estudio de diseminación. No se cuenta con exámenes previos. En ficha clínica se obtiene antecedente de artritis reumatoide, sin tratamiento. Hallazgos. Tráquea y bronquios de calibre normal, permeables. Engrosamiento difuso de las paredes bronquiales. Enfisema paraseptal en lóbulos superiores. Retículo periférico en lóbulos superiores, asociado a aisladas bronquiolectasias por tracción y a vidrio esmerilado peribroncovascular bilateral, también de predominio superior. No se observa panal. Patrón de atenuación en mosaico pulmonar bilateral, con áreas de vidrio esmerilado y otras hipodensas con disminución de calibre del vaso. Nódulo sólido de 5 mm en língula (imagen 145). Linfonodo intrapulmonar en lóbulo medio. Leve derrame pleural derecho y laminar a izquierda. Corazón de tamaño normal. Arteria pulmonar de calibre conservado. Aorta calibre normal, con placas de ateroma calcificadas en el cayado. Pequeñas adenopatía paratraqueal inferior derecha de 11 mm e hiliares derechas de hasta 12 mm. Erosiones en las superficies articulares esternoclaviculares y en la cara interna del manubrio esternal. No se observa lesiones óseas infiltrativas.
Impresión: Signos de enfermedad de la vía aérea y cambios fibróticos pulmonares predominio peribroncovascular, que pueden estar en contexto de enfermedad de base. Enfisema pulmonar. Leve derrame pleural derecho y laminar izquierdo. Pequeñas adenopatías mediastínicas e hiliares derechas. Leve ateromatosis aórtica.